Descripción de hallazgos: Aorta y arteria pulmonar permeables, de calibre normal. Corazón de tamaño normal. No se observa derrame pericárdico. Sonda enteral en esófago, avanzada hasta abdomen. No se observan adenopatías mediastínicas. Tráquea y bronquios principales permeables. Pulmones bien insuflados. No se observan focos de condensación ni masas pulmonares. En el presente control ya no son evidentes los nódulos descritos en el pulmón izquierdo. En el pulmón derecho se observan cuatro pequeños nódulos, sin variaciones al comparar con examen previo. No han aparecido nódulos pulmonares. No se observa derrame pleural ni neumotórax.
Impresión diagnóstica: Nódulos pulmonares derechos sin cambios al comparar con examen previo. Ya no son evidentes los nódulos pulmonares izquierdos.